Tomografía computada de tórax
Hallazgos: Artefactos por movimiento respiratorio. Múltiples placas de ateroma mixto en el arco aórtico y aorta descendente, algunas de contorno irregular. La aorta ascendente de diámetro máximo de 38 mm, el cayado aórtico mide 30 mm y la aorta descendente 31 mm. En la región proximal del cayado aórtico se observa una dilatación fusiforme leve con un diámetro de hasta 36 mm. No se identifica imágenes compatibles con disección en la porción torácica. Venas mediastínicas de trayecto y calibre normales. Aumento del grosor miocárdico concéntrico que reduce el lumen ventricular izquierdo. Calcificaciones de las arterias coronarias. Pericardio sin alteraciones. Árbol traqueobronquial principal permeable. Bronquiectasias cilíndricas en segmento basal posterior del LID. Parénquima pulmonar sin imágenes de condensación. No se aprecia derrame pleural. Sin lesiones óseas traumáticas ni destructivas. Calcificación del ligamento anterior de los cuerpos vertebrales medios dorsales.
Impresión: Dilatación aneurismática del cayado aórtico. Ateromatosis aortocoronaria. Leve dilatación bronquial basal derecha.